TC de tórax
Hallazgos: Arbol traqueobronquial permeable. No se observa condensación. Nódulos pulmonares menores de 4 mm sin cambios al comparar con examen anterior. Grandes vasos mediastínicos de trayecto y calibre normales. La aorta ascendente mide 31 mm de diámetro y la descendente 25 mm. El tronco de la arteria pulmonar mide 21 mm. Escasas calcificaciones parietales aórticas y coronarias. Corazón de tamaño normal. Pericardio sin alteraciones. Linfonodo retrocrural derecho de 8 mm de diámetro en su eje menor. No se observa derrame pleural. Linfonodos hiliares y mediastínicos de tamaño normal.
Impresión diagnóstica: Examen sin cambios al comparar con estudio previo.